TC DE TÓRAX

HALLAZGOS:
Árbol traqueo-bronquial principal permeable. Lesiones de aspecto fibrocicaticial en ambos ápices pulmonares mayor a derecha, sin cambios. Tenues opacidades en vidrio esmerilado parcheados del LSD y nódulos de distribución centrolobulilares, algunos de ellos con morfología en árbol en brote, mayor hacia el segmento posterior del mismo lóbulo que se identifican de menor densidad y extensión con respecto a estudio previo. Bronquiectasias varicosas del segmento posterior del LSD y segmento superior del LID, actualmente con menor engrosamiento de las paredes bronquiales, con aislados tapones mucosos subsegmentarios. Bandas cicatriciales basales bilaterales. Placas pleurales calcificadas bilaterales mayor a izquierda, csin cambios, Corazón de tamaño normal. Pericardio fino. Grandes vasos mediastínicos de trayecto y calibre normales. Moderada ateromatosis parcialmente calcificada del arco aórtico, troncos supraaórticos. Linfonodos mediatínicos parcialmente calcificados. No se observan linfonodos aumentados de tamaño. Fractura de aspecto antiguo del tercer y cuarto arco costal anterior izquierdo.

IMPRESIÓN:
Examen sin hallazgos sugerentes de enfermedad neoplásica. Bronquiectasias varicosas, las que exhiben menor engrosamiento bronquial y menor ocupación mucosa. Disminución en extensión y densidad de las opacidades en vidrio esmerilado y nódulos centrolobulilares del LSD, de probable origen inflamatorio-infeccioso. Placas calcificadas pleurales sin cambios.